DESCRIPCIÓN DE HALLAZGOS:
Examen limitado por artefacto de movimiento hacia las bases. Tubo endotraqueal a 45 mm de la carina. Secreciones endoluminales en los bronquios segmentarios para los segmentos superior, basal posterior y basal lateral del lóbulo inferior derecho y superior y basal posterior del lóbulo inferior izquierdo. Resto del árbol traqueo-bronquial principal permeable. Condensaciones en ambos segmentos basales posteriores y laterales y otros focos asociados a áreas en vidrio esmerilado en el resto de los segmentos de los lóbulos inferiores, lóbulo medio y ambos lóbulos superiores. Leve a enfisema centrolobulillar y paraseptal, con áreas quísticas de hasta 27 mm en la língula. Leve derrame pleural bilateral, mayor a izquierda. Corazón de tamaño normal. Grandes vasos mediastínicos de trayecto y calibre normales. Ateromatosis cálcica aorto-coronaria y de vasos supraaórticos. No se observan linfonodos mediastínicos aumentados de tamaño. Catéter venoso central yugular derecho con extremo distal en vena cava superior. Marcapaso unicameral, con electrodo en ventrículo derecho. Esqueleto torácico sin lesiones traumáticas ni infiltrativas evidentes.

IMPRESIÓN:
Condensaciones y áreas en vidrio esmerilado bilaterales con mayor compromiso de ambas bases, probablemente en contexto inflamatorio-infeccioso. Se sugiere controlar. Enfisema pulmonar leve. Ateromatosis aorto-coronaria y de vasos supraaórticos.